Informe de TC de tórax

Hallazgos:
En el territorio vascular pulmonar no se observan defectos de llene que sugieran tromboembolismo. El tronco de la arteria pulmonar mide 24 mm. Corazón de tamaño normal. La relación ventrículo derecho-ventrículo izquierdo es menor de uno. Aorta torácica de calibre conservado. Linfonodos hiliares y mediastínicos normales. Tráquea y bronquios permeables, de calibre normal. Parénquima pulmonar de estructura conservada, sin focos de condensación. No se observa derrame pleural.

Impresión diagnóstica:
Examen negativo para tromboembolismo pulmonar.